TOMOGRAFÍA COMPUTADA DE TÓRAX
HALLAZGOS: Árbol tráqueo-bronquial principal permeable. Grandes vasos mediastínicos de trayecto y calibre normal. No se observan imágenes de condensación. Atelectasia subsegmentaria del segmento anterior del lóbulo medio.. Nódulos en vidrio esmerilado de 9mm en LSD. (imagen 69) Pequeño nódulo sólido en base pulmonar izquierda de 4mm. (imagen 143) Derrame pleural derecho de leve a moderada cuantía, de densidad homogénea, sin engrosamiento pleural visible. No se observa linfonodos mediastínicos aumentados de tamaño. Corazón de tamaño normal. Cambios quirúrgicos en el esófago inferior. Nódulo tiroideo izquierdo de 14 mm.
IMPRESIÓN DIAGNÓSTICA: Nódulo en vidrio esmerilado de 9 mm en LSD y nódulo sólido de 4 mm en base pulmonar izquierda de naturaleza indeterminada. Derrame pleural derecho.